Descripción de hallazgos: Tráquea y bronquios permeables, de calibre normal. Escasas opacidades en vidrio esmerilado bilaterales periféricas y peribronquiales. Nódulo de 6 mm en el LM (imagen 195). Bandas atelectásicas basales bilaterales. No se observa derrame pleural. Aorta torácica y arteria pulmonar de calibre conservado. Corazón de tamaño normal. Linfonodos hiliares y mediastínicos de tamaño normal. Estructura ósea sin lesiones.
Impresión: Escasos foco de vidrio esmerilado bilaterales inespecíficos, que pueden corresponder a neumonia covid19. Nódulo del LM indeterminado.